Antecedente clínico: CA de colon operado. Se cuenta con tomografía computada previa de Septiembre 2017. Tráquea y bronquios principales. Estructuras vasculares mediastínicas de trayecto y calibre normal. No se observa linfonodos mediastínicos aumentados de tamaño. Se ha hecho evidente un nódulo sólido de 5 mm de diámetro en el segmento superior del lóbulo inferior derecho (imagen 137), sin cambios significativos. Corazón de tamaño normal. Pericardio fino.

IMPRESIÓN:
Pequeño nódulo pulmonar de naturaleza indeterminada en el lóbulo inferior derecho.